Tomografía computada de tórax
Descripción de hallazgos: Tráquea y bronquios principales permeables. Grandes vasos mediastínicos de trayecto y calibre normal. Opacidad nodular de segmento lingular inferior de 8 mm, (imagen 233), sin cambios. Opacidades nodulares periféricas del lóbulo inferior derecho de 5 y 7 mm (imágenes 157 y 163), sin cambios. Leve enfisema centrolobulillar y paraseptal , con predominio en lóbulo superior izquierdo. No se observa derrame pleural. No se observa linfonodos mediastínicos aumentados de tamaño. Calcificaciones parietales marginales supraaórticos y en arco aórtico, sin cambios. Corazón de tamaño normal. No se observa derrame pericárdico. Hernia hiatal por deslizamiento. Esqueleto torácico sin lesiones óseas traumáticas ni destructivas. Cambios degenerativos en columna dorsal. Reservorio de quimioterapia en plano subcutáneo torácico izquierdo, con extremo distal en vena innominada, sin cambios.
Impresión diagnóstica: Nódulos pulmonares sólidos, estables. Leve enfisema pulmonar paraseptal y centrolobulillar, sin cambios significativos. Hernia hiatal Ateromatosis aórtica y de vasos supraaórticos, estable.